Descripción de hallazgos:
Árbol tráqueo-bronquial principal permeable. No se observa focos de condensación. Nódulos pulmonares sólidos ubicados en el lóbulo superior derecho, de 2 mm (imagen 51), lóbulo inferior derecho de 4 mm (imagen 80), língula de 3 mm (imagen 80) y lóbulo inferior izquierdo (imagen 114), sin cambios significativos respecto de estudio previo. Corazón de tamaño normal. Pericardio sin alteraciones. No se observa derrame pleural. Grandes vasos mediastínicos de calibre y trayecto normales. Ateromatosis cálcica aórtica. Reservorio de quimioterapia en la región pectoral izquierda con catéter venoso central cuyo extremo distal se ubica en el tronco braquiocefálico izquierdo. No se observa linfonodos mediastínicos aumentados de tamaño. Esqueleto torácico sin lesiones óseas traumáticas ni destructivas evidentes.

Impresión:
Nódulos pulmonares bilaterales, de naturaleza indeterminada, sin cambios respecto de estudio previo. Ateromatosis cálcica de aorta torácica.